Tomografía computada de tórax

Descripción de hallazgos:
Árbol traqueo-bronquial principal permeable. Pulmones sin imágenes de condensación. Han aparecido algunos nódulos pulmonares bilaterales, a izquierda en segmento apicoposterior del lóbulo superior (imagen 106) lingular superior (imagen 146), apical del lóbulo superior derecho (imagen 118 e imagen 133), medial de lóbulo medio (imagen 183). Todos menores de 2 mm. Persisten sin cambios, los nódulos a derecha de 4 mm en el segmento basal lateral (imagen 251) a izquierda de 4 mm en el segmento anterior del lóbulo superior (imagen 147) y de 3 mm en el segmento basal posterior del lóbulo inferior (imagen 217). Discretas bandas atelectásicas subsegmentarias bibasales. Superficies pleurales y pericárdicas sin alteraciones. Corazón de tamaño normal. Grandes vasos mediastínicos de trayecto y calibre normales. No se observa linfonodos mediastínicos aumentados de tamaño. Esqueleto torácico sin lesiones traumáticas ni infiltrativas evidentes. Catéter con reservorio en pared torácica derecha con extremo distal insinuado en aurícula derecha.

Impresión diagnóstica:
Aparición de pequeños nódulos pulmonares bilaterales, compatible con implantes secundarios.